Hallazgos:
Respecto de examen previo ha disminuido significativamente el derrame pleural izquierdo, persistiendo un derrame leve a nivel del seno costofrénico, cuya caracterización es limitada debido a que no se usó medio de contraste. A nivel paraaórtico se ve un área biconvexa del derrame, de 3 cm., que pudiera estar encapsulada. Derrame pleural derecho de leve cuantía, si bien algo mayor que en el estudio previo, sin evidencias de encapsulamiento, en este estudio no contrastado. Han disminuido significativamente las opacidades pulmonares, persistiendo un área pequeña de relleno alveolar peribronquial a nivel de la língula y condensación atelectásica bibasal. Tubo de drenaje pleural inferior izquierdo, cuyo extremo distal está en relación al derrame. Tubo traqueal bien posicionado, árbol traqueo bronquial principal permeable. Sonda enteral por esófago torácico, con extremo distal dirigido al abdomen. Vía venosa subclavia derecha con extremo distal en cava superior.